Informe de TC de tórax
Descripción de hallazgos: Examen con buena opacificación de la arteria pulmonar y sus ramas. No se observan defectos de llene en el árbol arterial pulmonar compatibles con trombos. Tronco de la arteria pulmonar de 30 mm de diámetro. Cámaras cardiacas de tamaño conservado. Aorta torácica de calibre normal, con diámetro máximo de 39 mm en aorta ascendente. Placas de ateroma parcialmente calcificadas. Árbol traqueobronquial principal permeable. Bandas atelectásicas subsegmentarias en lóbulo inferior derecho y lóbulo medio. No se observan nódulos pulmonares mayores de 5 mm. No se aprecian adenopatías mediastínicas. Dilatación del sistema ácigos y hemiácigos. Hernia diafragmática posterior derecha con ascenso de tejido adiposo y parcial del riñón derecho, sin signos de complicación ni cambios significativos. Tiroides aumentada de tamaño, con nódulo izquierdo sin cambios significativos. Estructura torácica ósea sin lesiones infiltrativas evidentes
Impresión: Examen sin evidencia de trombo embolismo pulmonar. Resto sin cambios.